TC de tórax

Descripción de hallazgos:
Tráquea y bronquios permeables. Pulmones hipo insuflados, con artefactos de movimiento. En el lóbulo superior derecho se observan focos de condensación en el segmento apical y opacidad en vidrio esmerilado que impresionan corresponder a la evolución de un foco infeccioso a este nivel. Correlacionar con radiografías previas, este foco ha disminuido. No se observan otras imágenes de condensación. En ambos lados se visualizan algunos nódulos menores de 10 mm. Leve derrame pleural bilateral. Grandes vasos de trayecto y calibre conservado. Corazón de tamaño normal. Leve derrame pericárdico. Linfonodos mediastínicos sin alteraciones.

Impresión:
Foco infeccioso en el lóbulo superior derecho que ha disminuido al correlacionar con radiografías previas. Leve derrame pleural bilateral. Derrame pericárdico. Pequeños nódulos pulmonares de naturaleza indeterminada.